Informe de TC de tórax
Hallazgos: Adecuada opacificación de la arteria pulmonar y de sus ramas principales, no identificando defectos de llene en el árbol arterial pulmonar de tromboembolismo pulmonar. Corazón de tamaño normal, sin signos de sobrecarga ventricular derecha. Calcificaciones en vasos coronarios. Tronco de la arteria pulmonar de calibre normal. Vía aérea central principal permeable. Pulmones hipoinsuflados y con artefacto de movimiento respiratorio. No identifico focos de condensación ni nódulos sospechosos mayores de 5 mm. Pequeño nódulo en lóbulo superior derecho (imagen 120), que ya estaba presente en estudio del año 2011. Opacidades parenquimatosas en el aspecto posterior de ambos lóbulos inferiores posiblemente hipoventilatorias y bandas atelectásicas en ambas bases. Superficies pleurales sin alteraciones. Mínima cantidad de líquido pericárdico. Aorta torácica de calibre conservado y con calcificaciones parietales. Troncos supraaórticos de configuración habitual, con placas ateromatosas. Existe una placa mixta en arteria subclavia izquierda, que parece determinar una estenosis mayor del 50%. No identifico linfonodos mediastínicos mayores de10 mm. Calcificación en linfonodos subcarinales . Glándula tiroides presenta aumento de tamaño y ecoestructura heterogéneo del lóbulo derecho, con extensión al mediastino superior y algunas imágenes nodulares en su espesor, que ha aumentado de mayor tamaño si se compara con estudio de 2011. Cambios degenerativos en columna dorsal, con algunas pequeñas imágenes hipodensas no caracterizables.
Impresión: Estudio negativo para tromboembolismo pulmonar. Bocio nodular con extensión intratorácica del lóbulo derecho. Considerar evaluar con ecografía de estimarse necesario. Ateromatosis aórtica, de vasos coronarios y troncos supraaórticos, con estenosis posiblemente mayor del 50% de la arteria subclavia izquierda.